Tomografía computada de tórax
Descripción de hallazgos: Árbol traqueo-bronquial principal permeable. Atelectasia subsegmentaria basal izquierda. Dos nódulos sólidos de 8 y 5 mm en el segmento posterior del LSD (imagen 87 y 107). Dos nódulos sólidos de 6 y 5 mm en el segmento basal posterior del LID (imagen 202 y 215). Nódulo de 2 mm en segmento basal posterior del LID en situación paravertebral (imagen 191). Nódulo sólido de 5 mm en el segmento apicoposterior del LSI (imagen 23). Superficies pleurales y pericardio sin alteraciones. Pequeña hernia de Bochdalek izquierda con contenido adiposo. Corazón de tamaño conservado. Calcificaciones en arterias coronarias. Grandes vasos mediastínicos de trayecto y calibre normales. Ateromatosis parcialmente calcificada del arco aórtico, aorta descendente y troncos supraaórticos Linfonodos hiliares derechos e izquierdos calcificados. No se observa adenopatías. No se observa lesiones óseas destructivas. Acuñamiento anterior del L1.
Impresión: Nódulos pulmonares bilaterales, posiblemente correspondan a implantes secundarios. Ateromatosis aortocoronaria.